Hallazgos: Árbol traqueo-bronquial principal permeable. No se observa imágenes de condensación. Múltiples nódulos pulmonares bilaterales, sin cambios respecto a examen anterior. Todos los nódulos de 4 o más mm son de ubicación subpleural o pericisural, con características de linfonodos intrapulmonar. El de mayor tamaño paracisural derecho mide 8 mm, (imagen 165). No han aparecido nuevos nódulos. Superficies pleurales y pericardio sin alteraciones. Corazón de tamaño normal. Grandes vasos mediastínicos de trayecto y calibre normales. No se observan linfonodos mediastínicos mayores de 10 mm. Esqueleto torácico sin lesiones traumáticas ni destructivas evidentes. Espondilosis dorsal.
Impresión: Nódulos pulmonares estables, los de mayor tamaño con características de linfonodos intrapulmonares.